INFORME DE TC DE TÓRAX

HALLAZGOS:
Árbol tráqueo-bronquial principal permeable. Pulmones bien insuflados, sin imágenes de condensación. Nódulos de 2 mm subpleural derecho (imagen 73) y en el segmento posterior del lóbulo superior izquierdo (imagen 47). Área focal de menor transparencia pulmonar en el lóbulo inferior izquierdo. Grandes vasos mediastínicos de trayecto y calibre normal. Placas de ateroma calcificado aorto-coronarias. No se observa derrame pleural ni derrame pericárdico. Corazón de tamaño normal. No se observa linfonodos mediastínicos aumentados de tamaño. Adenopatía pericardiaca y periesofágica de hasta 8 mm. Engrosamiento focal de aspecto neoplásico del fondo gástrico asociado a adenopatías de hasta 9 mm en el ligamento gastrohepático, gastroesplénico y perigástricas. Tiroides aumentada de tamaño en forma difusa presenta nódulos hipodensos tiroideos bilñaterales de hasta 5 mm. Espondilosis dorsal.

IMPRESIÓN:
Engrosamiento parietal gástrico de aspecto neoplásico asociado a adenopatías regionales según lo descrito. Se sugiere estudio dirigido. Pequeños nódulos pulmonares bilaterales de naturaleza indeterminada. Bocio multinodular. Ateromatosis aorto-coronaria.